TC de tórax

Descripción de hallazgos:
Vía aérea permeable. No se observan imágenes de condensación. Los nódulos que se controlan han aumentado de tamaño, por ejemplo, el nódulo del segmento basal anteromedial del lóbulo inferior izquierdo aumentó de 11 a 16 mm (imagen 207) y un nódulo del segmento basal posterior del lóbulo inferior izquierdo aumentó de 9 a 11 mm (imagen 229). Cambios post actínicos en lóbulos superiores y segmento superior del lóbulo inferior derecho. Superficies pleurales y pericardio sin alteraciones. Corazón de tamaño normal. Grandes vasos mediastínicos de trayecto y calibre normales. Ateromatosis aortica y coronaria. No se observa linfonodos mediastínicos aumentados de tamaño. Hernia hiatal. Prótesis humeral derecha. Espondilosis dorsal.

Impresión:
Nódulos pulmonares bilaterales compatibles con implantes secundarios, que han aumentado de tamaño. Ateromatosis aortocoronaria.